TC de tórax

Descripción de hallazgos:
Tráquea permeable. Engrosamiento bilateral de las paredes bronquiales. Ocupación del lumen del bronquio lobar inferior derecho y parte de los bronquios del LM por contenido hipodenso, posiblemente secreciones, así como en los bronquios distales de LM y LID. Moderado enfisema pulmonar de predominio paraseptal. Atelectasia y foco de condensación mal delimitado en el LM, especialmente del segmento medial, asociado a algunas imágenes nodulares centrolobulillares con distribución en árbol en brote. También se observan focos de relleno alveolar e imágenes centrolobulillares en el LID, especialmente en el segmento basal posterior. Opacidades en vidrio esmerilado peribroncovasculares y periféricas en el LII. No se observa derrame pleural. Tenues densidades reticulares pulmonares periféricas, más evidentes a izquierda. No se observa panalización. Grandes vasos mediastínicos de calibre conservado. Calcificaciones parietales aórticas y de troncos supraaórticos. Corazón de tamaño conservado. Extensas calcificaciones de arterias coronarias. Linfonodos cervicales inferiores izquierdos y mediastínicos prevasculares, paratraqueales superiores e inferiores derechos y subcarinales aumentados de tamaño hasta 18 mm. Esqueleto torácico sin lesiones destructivas.

Impresión diagnóstica:
Hallazgos compatibles con neumonía del LM y LID. Atelectasia de LM y LID, con signos de obstrucción bronquial parcial por secreciones. Opacidades alveolares de aspecto inflamatorio - infeccioso en LII. Enfisema y algunos signos de fibrosis pulmonar. Adenopatías mediastínicas. Ateromatosis aortocoronaria y de troncos supraaórticos.